TC de tórax
Hallazgos: Àrbol tráqueo bronquial principal permeable. No se observa imágenes de condensación ni nódulos de carácter sospechoso. Leve engrosamiento peribroncovascular perihiliar y bibasal. Atelectasias bibasales, mayor derecha, en relación con leve derrame pleural bilateral. Mínimo derrame pericárdico laminar. Corazón de tamaño normal. Grandes vasos mediastínicos de trayecto y calibre normales. No se observa linfonodos mediastínicos aumentados de tamaño. Linfonodos axilares bilaterales aumentados de tamaño de hasta 12 mm en el eje menor. Esqueleto torácico sin lesiones destructivas evidentes.
Impresión: Leve derrame pleural bilateral, asociado a focos atelectásicos bibasales. Adenopatías axilares bilaterales.